Tomografía computada de tórax

Hallazgos:
Árbol tráqueo-bronquial principal permeable. Grandes vasos mediastínicos de trayecto y calibre normal. Placas de ateroma calcificadas en aorta torácica descendente. Se observa falta de representación de segmentos basales posterior, lateral y anterior de la rama interlobar de la arteria pulmonar derecha. Atelectasia del lobulo inferior derecho, con clips quirúrgicos. Nódulo de 10mm en el segmento anteromedial basal del lobulo inferior izquierdo (previamente media 8mm). Han aparecido además numerosos nódulos pulmonares bilaterales. Derrame pleural derecho laminar. Linfonodo hiliar derecho presente en examen previo. Imágenes densas subcarinales. Corazón de tamaño normal. Reservorio de quimioterapia en hemitórax derecho con cateter cuyo extremo distal se observa en vena cava superior.

Impresión:
Numerosos nódulos pulmonares compatibles con implantes secundarios. Atelectasia del lóbulo inferior derecho, con cambios posquirúrgicos asociados. Falta de representación de ramas segmentarias basales de arteria interlobar derecha, que puede corresponder a trombo. Derrame pleural laminar derecho. Adenopatía hiliar derecha.